Tomografía computada de tórax
Antecedentes clínicos de Ca gástrico. Se dispone de tomografía computada previa del 27 de diciembre del 2018 para comparar. Hallazgos. Tráquea y bronquios principales permeables. Persiste nódulo de 6 mm en segmento basal posterior del lóbulo inferior derecho (imagen 106) sin cambios. Persisten pequeños nódulos no mayor de 3 mm, algunos calcificados y otros triangulares subcisurales bilaterales. No se han agregado nuevas lesiones nodulares pulmonares ni áreas de condensación. Discreta área de fibrosis focal en el lóbulo inferior derecho en relación a cambio degenerativos de la columna. Banda atelectásica subsegmentaria lingular. No se ha agregado derrame pleural. Corazón de tamaño normal. Ateromatosis coronaria, sin cambios. Calcificación del anillo mitral. Arteria pulmonar de 23 mm. Ateromatosis aórtica y de troncos vasculares supraaórticos, sin variación. No se han agregado adenopatías en mediastino Esófago sin engrosamientos nodulares categóricos. Nódulo tiroideo derecho hipodenso de 11 mm, sin cambios. No se han agregado lesiones óseas destructivas.
Impresión: Nódulo pulmonar en lóbulo inferior derecho, estable. No hay variaciones significativas respecto del control tomográfico previo.